Informe de TC de tórax
Hallazgos: Tráquea y bronquios fuentes permeables. Engrosamiento bronquial difuso. Focos de condensación en la regiones medias de los lóbulos superiores y lóbulos inferiores. Condensación y atelectasia casi completa del lóbulo medio, con bronquio principal permeable. No se observa nódulos sospechosos. Patrón de atenuación en mosaico pulmonar bilateral, con pequeños focos de vidrio esmerilado peribroncovasculares en los lóbulos superiores y zonas de menor densidad, con menor número de estructuras vasculares. No se observa derrame pleural. Grandes vasos mediastínicos de calibre normal. Corazón de tamaño normal, no se observa derrame pericárdico. No se observa adenopatías. Esqueleto torácico sin lesiones infiltrativas.
Impresión: Focos de condensación bilaterales, que pueden corresponder a neumonia. Atelectasia del lóbulo medio. Signos de bronquiolitis constrictiva.